Informe de TC de tórax
Hallazgos: Árbol traqueo-bronquial principal permeable. No se observa focos de condensación. Nódulos irregulares parcialmente calcificados en el segmento apicoposterior del lóbulo superior izquierdo que determinan dilatación bronquial y retracción pleuroparenquimatosa, sin variaciones significativas respecto a estudio previo. Opacidad nodular peribroncovascular en el segmento apical del lóbulo superior derecho y los nódulos calcificados en relación a la vía aérea distal, sin cambios. No se observan nuevos nódulos de aspecto sospechoso. Moderado enfisema centrolobulillar y leve enfisema paraseptal. No se observa derrame pleural. Mínimo derrame pericárdico. Corazón de tamaño normal. Pequeña calcificación en el plano valvular aórtico. Grandes vasos mediastínicos de calibre conservado. Placas de ateroma parcialmente calcificadas en arco aórtico, aorta descendente y en los vasos supraaórticos. Arterias bronquiales bilaterales dilatadas, con origen del arco y aorta torácica descendente, miden hasta 3 mm. No se observan linfonodos mediastínicos mayores de 10 mm. Esqueleto torácico sin lesiones destructivas evidentes. Pequeñas imágenes escleróticas en arcos costales izquierdos, sin cambios. Reservorio de quimioterapia en región pectoral derecha, con extremo distal del catéter en vena cava superior.
Impresión: Control Ca de colon sin signos de diseminación torácica. Cambios secuelares pulmonares bilaterales sin cambios. Moderado enfisema pulmonar Dilatación de arterias bronquiales. Ateromatosis aórtica. Leve derrame pericárdico, sin cambios.